TC de tórax

Descripción de hallazgos:
Abundantes adenopatías cervicales bajas bilaterales, en el mediastino supraaórtico, paratraqueales, región aorto pulmonar y subcarinal, que son confluentes, alcanza un diámetro de 31 mm. Los nódulos pulmonares que fueron descritos en estudio previo, no han presentado cambios significativos. Masa hiliar izquierda que produce estenosis de arteria interlobar, el bronquio para el lóbulo inferior izquierdo se ha ocluido por completo, con la consiguiente atelectasia con broncograma mucoso de este lóbulo, lo que se acompaña de un derrame laminar. Aorta y arteria pulmonar de calibre normales. Corazón de tamaño aumentado, signo de cirugía de re-vascularización miocárdica. No observo lesiones óseas sospechosas.

Impresión diagnóstica:
Adenopatías cervicales bajas, del mediastino y ambos hilios pulmonares, de leve mayor tamaño que en estudio previo. Masa hiliar izquierda produciendo oclusión del bronquio para el lóbulo inferior izquierdo, el cual se encuentra completamente atelectásico. Persistencia de múltiples nódulos pulmonares de aspecto indeterminado, los que no han variado. Enfisema pulmonar, de carácter leve. Enfermedad coronaria operada con cirugía de re-vascularización miocárdica.